Informe de TC de tórax

Hallazgos:
Árbol tráqueo-bronquial principal permeable. En el espacio prevascular se identifica timo de tamaño acorde a la edad del paciente. Grandes vasos mediastínicos de trayecto y calibre normal. Pulmones bien insuflados, sin focos de condensación Nódulo plano en vidrio esmerilado de 4mm. paracisural derecho. No se observa derrame pleural ni neumotórax. No se observa linfonodos mediastínicos aumentados de tamaño. Corazón de tamaño normal. Parénquima tiroideo hipodenso, de bordes mal definidos, asociado a adenopatías peritiroideas.

Impresión:
Pequeño nódulo paracisural derecho, de aspecto benigno. Los hallazgos descritos en glándula tiroides son sugerentes de tiroiditis aguda en evolución.